Hallazgos:
Árbol tráqueo-bronquial principal permeable. El bronquio del lóbulo inferior izquierdo se observa ocupado por material con aspecto de secreciones. Grandes vasos mediastínicos de calibre normal. Aorta elongada. Con placas ateromatosas calcificadas. Pulmones bien insuflados, sin imágenes de condensación. Lesión pulmonar apical derecho de 2,7 cm de diámetro, con densidad de partes blandas, de bordes irregulares con calcificaciones centrales y periféricas y bronquiectasias por tracción adyacentes. Leve enfisema centroacinar y paraseptal en ambos lóbulos superiores, mayor a derecha. Bandas atelectásicas subsegmentarias bibasales mayor a izquierda. asociado a disminución del volumen del lóbulo inferior izquierdo. Pequeños nódulos pulmonares calcificados de aspecto benigno. No se observa derrame pleural. No se observa linfonodos mediastínicos aumentados de tamaño. Aumento de tamaño cardiaco en forma global, con dilatación de las venas suprahepáticas. Calcificaciones del anillo valvular aórtico. Incidentalmente en el lóbulo tiroideo derecho se observa imagen redondeada de 6 mm. de aspecto quístico.

Impresión diagnóstica:
Lesión de aspecto cicatricial apical del lóbulo superior derecho. No es posible descartar un compromiso neoplásico subyacente. Imagen sugerente de tapon mucoso en el bronquio lobar inferior izquierdo. Enfisema pulmonar bilateral. Cardiomegalia global. Lesión de aspecto quístico tiroideo derecho. Ateromatosis calcica aórtica.